TC de tórax

Hallazgos:
Examen técnicamente adecuado, con buena opacificación de la arteria pulmonar y sus ramas. No se observan defectos de llene en el árbol arterial pulmonar compatibles con trombos. Tronco de la arteria pulmonar de 31 mm de diámetro. Aorta torácica de calibre y trayecto conservado. Dilatación del ventrículo y aurícula derechos, con relación VD/VI mayor a 1. Moderado derrame pericárdico y leve pleural bilateral. Adenopatía paratraqueal inferior derecha de 12 mm, periesofágica de 12 mm, axilares bilaterales de hasta 20 mm y retropectorales bilaterales de hasta 12 mm. Escaso tejido tímico de características conservadas. Árbol traqueo-bronquial principal permeable. No se observan focos de condensación ni nódulos sospechosos. Pequeños nódulos sólidos poligonales subpleurales menores de 5 mm, en el segmento basal lateral del lóbulo inferior izquierdo (imagen 233 y 271) en segmento lateral del lóbulo medio (imagen 218) y adyacente la cisura menor derecha (imagen 173). Finas bandas atelectásicas bibasales. No se observan lesiones óseas de aspecto agresivo.

Impresión:
Sin evidencia de tromboembolismo pulmonar. Dilatación atrio-ventricular derecha y del tronco de la arteria pulmonar. Moderado derrame pericárdico y leve pleural bilateral. Pequeñas adenopatías axilares y retropectorales bilaterales, periesofágica y paratraqueal derecha, inespecíficas.